Informe de TC de tórax
Hallazgos: Insuflación pulmonar adecuada. No se observa foco de condensación. En língula y lóbulo medio se observa densidades lineales de disposición subpleural que pueden corresponder a fenómenos atelectásicos o signos iniciales de fibrosis. Considerando que se disponen en zonas no gravitatorio dependientes, parece más posible la ultima alternativa. No se observa panalización. El árbol traqueo bronquial principal se observa permeable. Las estructuras vasculares mediastínicas no presentan alteraciones. No se observa linfonodos mediastínicos aumentados de tamaño. Aumento de tamaño del lóbulo tiroideo derecho el cual se insinúa en mediastino superior.
Impresión: Examen sin evidencias de neumonías. Hallazgos compatibles con fibrosis cortical inicial en língula y lóbulo medio. Bocio intra torácico.